TOMOGRAFÍA COMPUTADA DE TÓRAX

DESCRIPCIÓN DE HALLAZGOS:
Examen técnicamente adecuado, con buena opacificación de la arteria pulmonar y sus ramas. Defecto de llene central asociada a discreta dilatación que compromete las ramas arteriales lobares superior, media e inferior derechas con extensión a los segmentos proximales de sus respectivas ramas segmentarias, así como también la rama arteria segmentaria lingular, compatibles con trombosis. Tronco de la arteria pulmonar de 29 mm de diámetro. Relación VD/VI < 1. Ambos valores en rango normal. Restantes vasos mediastínicos sin alteraciones. Corazón de tamaño normal. No se observa derrame pericárdico. No se observan linfonodos mediastínicos aumentados de tamaño. Árbol traqueo-bronquial principal permeable. Parénquima pulmonar sin imágenes de condensación ni nódulos mayores de 4 mm. No se observa derrame pleural. Esqueleto torácico sin lesiones óseas destructivas.

IMPRESIÓN DIAGNÓSTICA:
Signos de tromboembolismo pulmonar agudo bilateral sin signos de sobrecarga derecha.